Tomografía computada de tórax

Hallazgos:
Tráquea y bronquiofuente permeables. Grandes vasos mediastínicos de calibre y trayecto conservado. Pulmones bien insuflados. No se observan imágenes de condensación. Persisten de igual morfología quistes observados en ambos pulmones y en todos los segmentos. No han aparecido nódulos pulmonares. Corazón de tamaño normal. Pericardio sin alteraciones. No se observan linfonodos mediastínicos aumentados de tamaño. No se observa lesiones en ventana ósea. No se observa derrame pleural ni neumotórax. Litiasis renal bilateral.

Impresión diagnóstica:
Control de Ca testicular con involución quística de metástasis pulmonares. No se observa nuevos nódulos pulmonares.